Informe de TC de tórax
Hallazgos: Vía aérea principal permeable. Pequeño traqueocele posterolateral izquierdo. Se han resuelto completamente los focos de vidrio esmerilado y condensaciones bilaterales visibles previamente. No se observa nódulos sospechosos. Resolución completa del derrame pleural y reexpansión casi completa de las atelectasias pasivas de lóbulos inferiores. Grandes vasos mediastínicos permeables y de calibre normal. Corazón de tamaño normal. No se observa derrame pericárdico. No se observan adenopatías mediastínicas ni axilares. Linfonodo paracardiaco de menor tamaño, mide 5 mm. Nódulo tiroideo estable. Esqueleto torácico sin lesiones de aspecto agresivo.
Impresión: Resolución completa de los focos neumónicos y del derrame pleural bilateral. Significativa reexpansión de las atelectasias de lóbulos inferiores. Resto sin cambios significativos.